Descripción de hallazgos:
Vía aérea principal permeable. Leve engrosamiento de las paredes bronquiales, especialmente en los lóbulos superiores. Opacidad focal de 9 mm en el segmento lateral del lobulo medio, con pequeñas formaciones quísticas adyacentes. Enfisema paraseptal y centrolobulillar de predominio en lóbulos superiores. No se observa derrame pleural ni neumotórax. Grandes vasos mediastínicos de trayecto y calibre conservados. Corazón de tamaño normal. Linfonodos mediastínicos menores de 10 mm y de morfología normal. Pequeña hernia hiatal por deslizamiento.

Impresión diagnóstica:
Enfisema pulmonar. Opacidad focal del lóbulo medio. Se sugiere control evolutivo para evaluar persistencia o crecimiento. Pequeña hernia hiatal por deslizamiento.